Tomografía computada de tórax
Descripción de hallazgos: Traqueas y vías aéreas principales permeables. Pulmones bien insuflados, sin imágenes categóricas de focos de condensación. No se identifican nódulos pulmonares evidentes. No se identifica derrame pleural ni neumotórax. Vasos mediastínicos de configuración habitual con calcificaciones aórticas y coronarias. Calcificaciones de velos de la válvula aórtica, compatible con esclerosis valvular. Foco de fibrosis pulmonar asociado a la presencia de osteofitos a nivel del receso acigo-esofágico. Cardiopatía coronaria operada con puentes aorto-coronarios y alambres de cerclaje esternal. No se identifican linfonodos aumentados de tamaño mediastínico.
Impresión diagnóstica: Examen sin signos de diseminación intratorácica. Signos de esclerosis valvular aórtica. Cardiopatía coronaria operada. Foco de fibrosis pulmonar a nivel del receso acigo esofágico.